Informe de TC de tórax
Hallazgos: Examen técnicamente adecuado, con buena opacificación de la arteria pulmonar y sus ramas. No se observan defectos de llene en el árbol arterial pulmonar compatibles con trombos. Tronco de la arteria pulmonar de 38 mm de diámetro con una relación Ao/Ap < 1. Corazón aumentado de tamaño con relación VD/VI < 1. Ateromatosis cálcica coronaria. Grandes vasos mediastínicos sin alteraciones. Arco aórtico y aorta descendente con escasas placas edematosas calcificadas parietales. No se observan adenopatías hiliares o mediastínicas mayores a 10 mm en su eje menor. Superficies pleurales y pericardio sin alteraciones. Árbol traqueo-bronquial principal permeable. Pulmones sin imágenes de condensación ni nódulos sospechosos. Opacidades lineales bilaterales de predominio basal sugerentes a atelectasia subsegmentarias bilaterales. Esqueleto torácico sin lesiones. En los cortes abdominales se identifica leve neumobilia, un nódulo suprarrenal izquierdo de 15 mm de diámetro de aspecto indeterminado. Hígado de forma normal. Presenta disminución difusa de su densidad. No Se identifican lesiones focales evidentes por este método estudio.
Impresión: Examen sin evidencias de tromboembolismo pulmonar. Escasas atelectasias subsegmentarias bilaterales. Ateromatosis cálcica coronaria y aórtica. Cardiomegalia. Esteatosis hepática difusa. Nódulo suprarrenal izquierdo de aspecto indeterminado. Leve neumobilia.